Informe de TC de tórax
Hallazgos: El nacimiento de las arterias coronarias es normal. La dominancia es derecha. La medición del calcio coronario es de 0 UA. Grandes vasos mediastínicos de calibre normal. Corazón de tamaño conservado, no se observa derrame pericárdico. Linfonodos mediastínicos paratraqueales superiores e inferiores bilaterales, subaórticos, paraórticos, prevasculares y subcarinales aumentados de tamaño hasta 12 mm en el eje menor. Linfonodos cervical inferior y axilares derechos levemente aumentados de tamaño. Parénquima pulmonar visible sin alteraciones. Pequeña hernia hiatal por deslizamiento.
Impresión: Score de calcio de 0 UH. Adenopatías mediastínicas. Pequeña hernia hiatal.